TC DE TÓRAX

HALLAZGOS:
Tráquea y bronquios principales de calibre conservado y permeable. Discreto aumento de grosor de las paredes bronquiales en ambos pulmones. Impactación del lumen de algunos bronquios subsegmentarios en el lobulo superior derecho. Aorta, arteria pulmonar y vasos supraaórticos de calibre conservado y permeable. Aumento de la densidad del parénquima pulmonar en vidrio esmerilado parcheado difuso, mayor en el lóbulo superior derecho. En el segmento basal lateral del lobulo inferior izquierdo se observa un grupo de 4 nódulos, cuyos diámetros van de 5 a 3 mm. No se observan focos de condensación ni derrame pleural. Cavidades cardiacas de tamaño normal. En los cortes abdominales altos se observa litiasis coraliforme renal izquierda Linfonodo aortopulmonar de 12 mm de diámetro

IMPRESIÓN DIAGNÓSTICA:
Aumento de la densidad pulmonar en vidrio esmerilado parcheado que en el contexto clínico del paciente pudiera estar en relación a hemorragia alveolar. Nódulos pulmonares izquierdos de naturaleza indeterminada. Litiasis coraliforme renal izquierda